Hallazgos: Árbol traqueo-bronquial principal permeable. Pared bronquial difusamente engrosada con bronquiectasias quísticas predominantemente en el segmento basal anteromedial del LII y en LM, e impactación mucosa de la vía aérea. En el lóbulo medio se asocia, con atelectasia completa, posiblemente crónica. Nódulos centrolobulillares en el segmento superior del LID y posterior del lóbulo superior derecho con configuración de árbol en brote. Superficies pleurales y pericardio sin alteraciones. Corazón de tamaño normal. Grandes vasos mediastínicos de trayecto y calibre normales. Linfonodos mediastínicos levemente aumentados de tamaño. Pequeña hernia hiatal. Esqueleto torácico sin lesiones.
Impresión: Bronquiectasias quísticas bilaterales con impactación mucosa de la vía aérea y signos de bronquiolitis infecciosa derecha. Atelectasia completa secundaria del lóbulo medio.